Hallazgos: Arbol tráqueo bronquial principal permeable. No se observa linfonodos mediastínicos aumentados de tamaño. Estructuras vasculares y mediastínicas sin alteraciones. Insuflación pulmonar adecuada. No se identifican nódulos pulmonares. Cámaras cardíacas de tamaño normal.
Impresión diagnóstica: Examen sin hallazgos sugerentes de compromiso intratorácico de su enfermedad de base.